TC DE TÓRAX

HALLAZGOS:
Árbol tráqueo-bronquial principal permeable. Grandes vasos mediastínicos de trayecto normal. Tronco de arteria pulmonar mide 34 mm. Placas de ateromatosis de predominio no calcificadas, de superficie marcadamente irregular en arco aortico y aorta descendente. Pequeño pseudoaneurisma de la union de aorta ascendente al arco, hacia posterior (11 mm.) Corazón de tamaño normal. Pulmones bien insuflados, con moderado a severo enfisema centrolobulillar, sin imágenes de condensación. Nódulo calcificado de 4 mm en segmento apicoposterior de LSD. Lineas atelectasicas en segmentos basales de LII y en la lingula del LSI. No se observa derrame pleural. No se observa linfonodos mediastínicos aumentados de tamaño.

IMPRESIÓN DIAGNÓSTICA:
Nódulo pulmonar en LSD, de naturaleza benigna. Moderado a severo enfisema. Atelectasias lineales en língula y LII. Ateromatosis calcica de la aorta con placas de alto riesgo, pseudoaneurisma de aorta ascendente.